HALLAZGOS: Se logra adecuado contraste de arterias pulmonares. Pequeño defecto en rama subsegmentaria del segmento superior del lobulo inferior derecho. Árbol tráqueo-bronquial principal permeable. Grandes vasos mediastínicos de trayecto y calibre normal. Ateromatosis aórtica. Atelectasias subsegmentarias de ambos lóbulos inferiores pasivas en relación a derrame pleural. Pulmones sin sombras de condensación ni nódulos. Derrame pleural bilateral mayor a izquierda. No se observa linfonodos mediastínicos aumentados de tamaño. Corazón de tamaño normal con signos de hipertrofia concéntrica del ventrículo izquierdo.
IMPRESIÓN: Tromboembolia en rama subsegmentaria del lobulo inferior derecho. Atelectasias subsegmentarias de lóbulos inferiores bilaterales mayor a izquierda. Derrame pleural bilateral mayor a izquierda. Hipertrofia ventricular izquierda. Ateromatosis aórtica